INFORME DE TC DE TÓRAX
HALLAZGOS: Árbol traqueo bronquial principal permeable. Bandas atelectásicas subsegmentarias bibasales. No se observan imágenes de condensación. No se observa nódulos mayores de 4 mm. Nódulo de 5 mm de densidad cálcica en lóbulo medio. Superficie pleural y pericardio sin alteraciones. Corazón de tamaño normal. Ateromatosis cálcica aórtica. Placas de ateroma blandas en aorta descendente. Grandes vasos mediastínicos de calibre y trayecto normales. No se observan linfonodos mediastínicos, aumentados de tamaño. Calcificación del ligamento longitudinal anterior en cuerpos vertebrales dorsales. Espondilosis dorsal multisegmentaria. No se observan lesiones infiltrativas en esqueleto óseo visible.
IMPRESIÓN: Nódulo calcificado de aspecto benigno en el lóbulo medio. Ateromatosis severa de la aorta torácica.